TC de tórax

Hallazgos:
Nódulo de 3 mm de diámetro en el segmento apical del lóbulo superior derecho. Árbol traqueo bronquial principal permeable. No se observan linfonodos mediastínicos aumentados de tamaño. Estructuras vasculares mediastínicas sin alteraciones. Cámaras cardíacas de tamaño normal. No se observa derrame pericárdico. No se observa derrame pleural.

Impresión:
Pequeño nódulo pulmonar de naturaleza indeterminada.